TC de tórax
Hallazgos: En el lóbulo superior derecho persisten los cambios cicatriciales descritos en estudios previos, sin variaciones, asociado a dilatación bronquial, enfisema local y nódulos calcificados. En el segmento superior del lóbulo inferior derecho también se observa un nódulo calcificado y otro con morfología poligonal, sin variaciones. Persiste en este examen nódulos centrolobulillares con morfología de árbol en brote descritas en estudio de noviembre del 2010, que se asocian a dilatación, engrosamiento bronquial y ocupación del lumen bronquial por secreciones. En la región central hay un nódulo de 11 mm, que estaba presente en estudio previo y este no presenta variaciones. Estas alteraciones son sugerentes de una enfermedad infecciosa y al comparar con el examen anterior muestra disminución del componente relleno-alveolar en relación a un bronquio que se encuentra dilatado a este nivel. En el segmento lateral del lóbulo inferior izquierdo se observa un nódulo de 4 mm, que no muestra cambios en su tamaño en los controles.
Impresión: Cambios cicatriciales en el lóbulo superior derecho. Nódulos pulmonares sin cambios de tamaño al comparar con estudios previos. Persiste el compromiso de aspecto inflamatorio - infeccioso del árbol bronquial en el segmento superior del lóbulo inferior derecho.